Descripción de hallazgos:
Árbol traqueo-bronquial principal permeable. Pulmones sin imágenes de condensación. Nódulo sólido de 4 mm en el segmento superior del lóbulo inferior derecho (imagen 172). Banda atelectásica lingular. Superficies pleurales y pericardio sin alteraciones. Corazón de tamaño normal. Los vasos mediastínicos presentan trayecto y calibre normales. No se observa linfonodos mediastínicos aumentados de tamaño. No se observa lesiones óseas agresivas. Fractura del quinto arco costal anterior izquierdo con signos de consolidación avanzada y dudosas fracturas no desplazadas del tercer y cuarto arco costales anteriores izquierdos. Espondilosis dorsal y leve acuñamiento de cuerpo vertebral T11. Reservorio de quimioterapia izquierdo con extremo de catéter en vena cava superior.

Impresión:
Pequeño nódulo pulmonar derecho de naturaleza indeterminada. Fractura costal izquierda y leve acuñamiento de cuerpo vertebral dorsal inferior.